Hallazgos:
Estudio con artefactos de movimiento. En este contexto se observa: Árbol traqueo-bronquial principal permeable. Atelectasia completa del LID con ascenso y adelgazamiento de la mitad posterior del hemidiafragma derecho y mínimo derrame pleural ipsilateral. Parénquima pulmonar sin imágenes de condensación. Enfisema paraseptal apical bilateral. Corazón desplazado a derecha, de tamaño normal. Grandes vasos mediastínicos de trayecto y calibre normales. No se observan adenopatías mediastínicas. Adenopatía cervical inferior izquierda de 10 mm. Esqueleto torácico sin lesiones. Proyectil con densidad metálica adyacente a la pared posterior de la aurícula izquierda.

Impresión:
Los hallazgos en relación al hemidiafragma derecho son sugerentes de eventración, con atelectasia secundaria del lóbulo inferior derecho. Leve derrame pleural derecho. Proyectil alojado adyacente a la aurícula izquierda. Leve enfisema pulmonar. Adenopatía cervical inferior izquierda.